TC DE TÓRAX

HALLAZGOS:
Árbol tráqueo-bronquial principal permeable. Pequeño traqueocele posterolateral derecho en traquea proximal. Grandes vasos mediastínicos de trayecto y calibre normal. Pequeña placa parietal calcificada en aorta descendente proximal. Insuflación pulmonar adecuada. No se observa derrame pleural. No se observa linfonodos mediastínicos aumentados de tamaño. Corazón de tamaño normal. No se observa derrame pericárdico.

IMPRESIÓN:
Examen sin hallazgos patológicos significativos.